Hallazgos: Tráquea y bronquios permeables, de calibre normal. Pequeño traqueocele derecho. Condensación en ambos lóbulos inferiores, mayor a derecha, asociado a algunas opacidades nodulares peribronquiales en el lóbulo medio Derrame pleural laminar bilateral. Grandes vasos de trayecto normal. La aorta ascendente mide 40 mm y la aorta descendente 30 mm. El tronco de la arteria pulmonar principal mide 28 mm. Corazón de tamaño normal. Pericardio sin alteraciones. Linfonodos hiliares y mediastínicos normales.
Impresión: Condensación basal bilateral con aspecto de neumonia. Leve aumento de calibre de la aorta ascendente.